TC de tórax

Hallazgos:
Árbol traqueo-bronquial principal permeable. Cambios de aspecto postratamiento y material de sutura en el lóbulo superior derecho y lóbulo medio, sin cambios. Nódulos pulmonares bilaterales de hasta 5 mm, sin cambios de tamaño con respecto a exámenes previos. Corazón de tamaño normal. Aorta de trayecto y calibre normal. Aumento del calibre de la arteria pulmonar ya conocido, sin cambios Linfonodos mediastínicos de tamaño normal. No se observa adenopatías axilares. Fractura del cuerpo vertebral de L1 con aplastamiento de su plataforma superior . Secuela de fracturas costales posteriores derechas. Tornillos en ambas cabezas humerales.

Impresión:
Nódulos pulmonares bilaterales sin cambios de tamaño. Fractura del cuerpo vertebral L1.